TC de tórax

Descripción de hallazgos:
Vía aérea principal permeable. Persisten numerosos nódulos pulmonares bilaterales, algunos cavitados, de similar tamaño que en examen previo. No se observa derrame pleural ni neumotórax. Grandes vasos mediastínicos de calibre conservado. Como variante anatómica hay origen aberrante de la arteria subclavia derecha. Algunas placas de ateromas parcialmente calcificadas parietales aórticas. Corazón de tamaño normal. No se observa derrame pericárdico. Linfonodos mediastínicos de morfología y tamaño normales. Pequeña hernia hiatal por deslizamiento. Reservorio de quimioterapia en pared torácica anterior derecha, con catéter con extremo en vena cava superior. Persiste imagen esclerótica de 8 mm en el cuerpo vertebral T7, sin cambios respecto a examen previo.

Impresión:
Nódulos pulmonares bilaterales compatibles con implantes secundarios, sin variaciones significativas de tamaño respecto a examen previo. Ateromatosis cálcica aórtica.